Hallazgos: Tráquea y bronquios principales permeables. Múltiples opacidades de relleno alveolar en segmentos basales de ambos lóbulos inferiores y en segmento medial de lóbulo medio. Derrame pleural bilateral de carácter leve. Aorta torácica y grandes vasos de calibre conservado, con algunas calcificaciones parietales, al igual que arterias coronarias. No se observa linfonodos mediastínicos mayores de 10 mm de diámetro. Corazón aumentado de tamaño. No se identifica derrame pericárdico. No se observa lesiones óseas traumáticas ni destructivas en esternón, arcos costales ni columna dorsal visible.
Impresión diagnóstica: Focos de condensación en lóbulo medio y ambos lóbulos inferiores asociados a derrame pleural bilateral de carácter leve. Cardiomegalia. Ateromatosis cálcica aorto-coronaria.